Tomografía computada de tórax
Descripción de hallazgos: Arbol traqueo-bronquial principal permeable. El nodulo en vidrio esmerilado del lóbulo superior derecho ha desaparecido. No se observa focos de condensación ni nódulos de aspecto sospechoso. No hay evidencias de derrame pleural ni pericárdico. Linfonodos mediastínicos de tamaño normal. Vasos mediastínicos de calibre conservado. Cámaras cardíacas de tamaño normal. Cálculos calcificados en vesícula biliar. Esqueleto óseo sin alteraciones relevantes.
Impresión diagnóstica: Resolución del nódulo derecho descrito en examen previo. Colelitiasis.